Hallazgos:
Fracturas costales múltiples derechas. Leve enfisema subcutáneo. Moderado derrame pleural derecho asociado a condensación y disminución de volumen en el lóbulo inferior. No se observa neumotórax. Bandas atelectásicas basales izquierdas. Grandes vasos de configuración y calibre normal. Corazón de tamaño conservado. Linfonodos de tamaño y estructura normal. Fractura de clavícula derecha.

Impresión:
Fracturas costales múltiples derechas y de clavícula. Moderado derrame pleural asociado a condensación del lóbulo inferior. Discreto enfisema subcutáneo.